Hallazgos:
Tráquea y bronquios principales permeables. Tubo traqueal con extremo insinuado en bronquio derecho. Catéter de arteria pulmonar yugular derecho, con extremo distal en segmentaria del LID. Vía venosa subclavia izquierda con extremo distal en tronco izquierdo. Catéter yugular izquierdo con extremo distal insinuado en tronco izquierdo. Cambios postquirúrgicos de recambio de la válvula aórtica, y tubo de aorta ascendente hasta arco distal, con algunas burbujas de gas a su alrededor. También existe burbujas y pequeña colección hemática en el mediastino anterior. En el saco pericárdico lateralizado a izquierda se observa una colección con densidad hemática, de aproximadamente 5 cm de espesor. Neumotórax laminar bilateral. Moderado derrame pleural izquierdo, derrame laminar derecho. Atelectasia pasiva de ambos lóbulos inferiores mayor a izquierda, con bronquios permeables. Tubo pleural basal bilateral, tubo pleural dirigido a anterior derecho. Dilatación severa de la aorta descendente, que determina compresión del bronquio izquierdo, así como de aurícula izquierda. En las imágenes de abdomen superior destaca líquido libre perihepático y periesplénico en escasa cantidad.

Impresión diagnóstica:
Cambios propios de cirugía reciente de la aorta ascendente. Significativo derrame pericárdico lateral izquierdo hemático. Derrame pleural bilateral, atelectasia basal mayor a izquierda. Dilatación remanente severa de la aorta descendente torácica. Leve ascitis.